INFORME DE TC DE TÓRAX

DESCRIPCIÓN DE HALLAZGOS:
En esófago distal se identifica una probabe laceración de la mucosa, sin comprometer toda la pared. No se identifica neumomediastino ni signos de mediastinitis. Árbol tráqueo-bronquial principal permeable. Grandes vasos mediastínicos de trayecto y calibre normal. Pulmones bien insuflados, sin sombras de condensación. Nódulo de 4 mm en el segmento posterior del lóbulo inferior derecho, adosado a la superficie pleural. No se observa derrame pleural. No se observa linfonodos mediastínicos aumentados de tamaño. Corazón de tamaño normal.

IMPRESIÓN DIAGNÓSTICA:
Laceración de la mucosa esofágico distal Nódulo pulmonar de naturaleza indeterminada, adosado a la superficie pleural (posiblemente linfonodo intrapulmonar).